TOMOGRAFÍA COMPUTADA DE TÓRAX

DESCRIPCIÓN DE HALLAZGOS:
Vía aérea principal permeable. No se observa focos de condensación. Trazas de enfisema centroacinar. Tenue vidrio esmerilado difuso de distribución parcheada, que ya estaba presente en tomografía de marzo. Derrame pleural leve a derecha y laminar a izquierda. No se observa neumotórax. Grandes vasos mediastínicos permeables. Aumento de calibre del tronco arteria pulmonar, mide 36 mm. Calcificaciones parietales aórticas. Menor calibre de la vena yugular interna izquierda, lo que puede estar dado por secuelas de trombosis. Corazón de tamaño normal. Prótesis valvular mitral. Leve cantidad líquido pericárdico predominantemente en receso superior, rodeando la aorta ascendente. calcificaciones coronarias. Colección redondeada retroesternal de 25 x 35 mm, con densidad de aproximadamente 50 UH, sin pared delimitada realzante ni alteraciones significativas de la densidad del tejido adiposo circundante, en contacto con la tabla interna del esternón. Linfonodos mediastínicos de hasta 13 mm a nivel paratraqueal inferior derecho y subaórtico. Pequeña hernia hiatal por deslizamiento. Catéter yugular derecho con extremo distal en vena cava superior. Marcapasos subcutáneo pectoral izquierdo, con extremos de electrodos en orejuela derecha y dos en VD, uno en el tercio medio y otro en el tercio apical.. Electrodos epicárdicos. Alambres de esternotomía continuos, la separación máxima entre los segmentos esternales es de 2 mm. Leve aumento de densidad del tejido adiposo subcutáneo preesternal.

IMPRESIÓN:
Leve derrame pleural derecho y laminar izquierdo. Colección de aspecto hemático retroesternal, posiblemente residual postquirúrgica. Leve cantidad líquido pericárdico. Adenopatías mediastínicas. Dilatación de la arteria pulmonar. Ateromatosis aortocoronaria. Vidrio esmerilado difuso bilateral persistente, puede corresponder a enfermedad pulmonar intersticial.